TC de tórax

Descripción de hallazgos:
Examen técnicamente adecuado, con buena opacificación de la arteria pulmonar y sus ramas. No se observan defectos de llene en el árbol arterial pulmonar compatibles con trombos. Tronco de la arteria pulmonar de 35 mm de diámetro. Cardiomegalia. Cámaras cardiacas con relación VD/VI < 1. Calcificaciones coronarias. Grandes vasos mediastínicos sin alteraciones. No se observan linfonodos mediastínicos aumentados de tamaño. Extensa ateromatosis calcificada aórtica y de vasos supraaórticos. Superficies pleurales y pericardio sin alteraciones. Árbol traqueo-bronquial principal permeable. Pulmones sin imágenes de condensación. nodulo de 6 mm en segmnto posteior lobulo superior derecho, Nodulo de 12 mm segmento supeior de lobulo inferior derecho de naturaleza indeterminada. Esqueleto torácico sin lesiones traumáticas evidentes.

Impresión diagnóstica:
Examen sin evidencias de tromboembolismo pulmonar. Signos de hipertensión pulmonar. Cardiomegalia. Ateromatosis calcificada aórtica, de vasos supraaórticos y coronaria. Nodulos pulmonares de naturaleza indeterminada, Pudiera ser secuelar.